INFORME DE TC DE TÓRAX

HALLAZGOS:
Arbol traqueobronquial principal permeable. Pequeño engrosamiento de aspecto nodular en la pared lateral derecha de la tráquea superior que no se modifica en imágenes post expectoración. Pulmones adecuadamente insuflados, sin imágenes de condensación ni nódulos. Han disminuido las opacidades en vidrio esmerilado en los segmentos basales de ambos lóbulos inferiores, especialmente a derecha. Finas bandas atelectásicas predominantemente en lóbulos pulmonares derechos. Se observan algunas imágenes aisladas de enfisema centrolobulillar y paraseptal. Superficies pleurales y pericardio sin alteraciones. Corazón de tamaño normal. Grandes vasos mediastínicos de calibre normales. Placas ateromatosas cálcicas en arco aórtico y arterias coronarias. Drenaje venoso anómalo de vena pulmonar superior derecha la que desemboca en Vena cava superior Linfonodos mediastínicos ligeramente aumentados de tamaño, de hasta 14 mm. Esqueleto torácico sin lesiones.

IMPRESIÓN:
Disminución de las opacidades bibasales en vidrio esmerilado respecto a examen previo. Bandas atelectásicas en lóbulos pulmonares derechos. Ateromatosis cálcica de arco aórtico y arterias coronarias. Discreto engrosamiento nodular de la tráquea proximal, de naturaleza indeterminada. Drenaje venoso anómalo derecho parcial.